Tomografía computada de tórax

Hallazgos:
Árbol traqueo-bronquial principal permeable. Pulmones adecuadamente insuflados, sin imágenes de condensación. Opacidades reticulares intralobulillares y en vidrio esmerilado de localización periférica, con predominio de las bases, asociado a escasas bronquiectasias por tracción, sin cambios con estudio anterior. No se observa panal. Nódulo de 4 mm, ubicado en cisura menor, sin cambios con examen previo. Superficies pleurales sin alteraciones. Corazón de tamaño normal. Pericardio sin alteraciones. Calcificaciones parietales aorticas y coronarias. Grandes vasos mediastínicos de trayecto y calibre normales. No se observan linfonodos mediastínicos aumentados de tamaño. Esqueleto torácico sin lesiones.

Impresión:
Signos de enfermedad intersticial difusa, con escasos elementos de fibrosis, sin cambios con estudio previo. Nódulo pulmonar sin cambios.